Descripción de hallazgos: Árbol traqueo-bronquial principal permeable. No se identifica imágenes de condensación. Los múltiples nódulos pulmonares subpleurales y perilinfáticos bilaterales, conocidos, no presentan variaciones significativas en tamaño ni número. No han aparecido otros nódulos. Persisten finas calcificaciones pulmonares ramificadas de predominio basal, sin variaciones. Superficies pleurales y pericardio sin alteraciones. Corazón de tamaño normal. Grandes vasos mediastínicos de trayecto y calibre normales. Placas ateromatosas parcialmente calcificadas del arco aórtico y del tronco de los vasos supraaórticos. No han aparecido linfonodos mediastínicos aumentados de tamaño. Esqueleto torácico visible sin lesiones traumáticas ni infiltrativas evidentes. Espondilosis dorsal. Reservorio de quimioterapia pectoral derecho, con extremo distal en la vena cava superior.
Impresión: Examen sin hallazgos sugerentes de diseminación en el tórax. Ateromatosis aórtica. Resto del examen sin cambios significativos.